TC de tórax

Descripción de hallazgos:
Vía aérea principal permeable. No se observa focos de condensación ni nódulos pulmonares sospechosos. Tres nódulos pulmonares calcificados, el mayor subpleural de 3 mm en el segmento anterior del lóbulo superior izquierdo, benignos. Bandas atelectásicas basales izquierdas. No se observa derrame pleural. Grandes vasos mediastínicos de trayecto y calibre conservados. Corazón de tamaño normal. Calcificaciones coronarias. Linfonodos mediastínicos de tamaño normal.

Impresión:
Examen sin evidencias de diseminación secundaria. Ateromatosis coronaria.